INFORME DE TC DE TÓRAX
HALLAZGOS: Aorta ascendente, arco aortico y aorta toráxica descendente de calibre conservado, sin imágenes de diseccion ni aneurismas. Placas de ateroma calcificadas en arco aortico y aorta descendente. Calcificaciones a nivel de las arterias coronarias. Arteria pulmonar de calibre conservado. Árbol tráqueo-bronquial principal permeable. Pulmones bien insuflados, sin sombras de condensación. Pequeño nódulo calcificado de 3mm en el segmento anterior del lobulo superior izquierdo. No se observa derrame pleural. No se observa linfonodos mediastínicos aumentados de tamaño. Corazón de tamaño normal. Trombo en el apex del ventrículo izquierdo. Hipoperfusión de la pared septal, anterior, y lateral en tercio medio y apical, compatible con infarto.
IMPRESIÓN DIAGNÓSTICA: Nódulo pulmonar calcificado de aspecto benigno Ateromatosis calcica de aorta y coronarias. Trombo en el ventrículo izquierdo. Infarto pared septal, anterior y lateral.